INFORME DE TC DE TÓRAX

HALLAZGOS:
Árbol traqueo-bronquial principal permeable, con escasa secreciones. Tubo traqueal a 4 cm de la carina. Persisten algunas opacidades en vidrio esmerilado en ambos lóbulos superiores, con engrosamiento septal liso, de mayor cuantía. Opacidades apicales pulmonares bilaterales de aspecto residual, sin cambios. Atelectasias de lóbulos inferiores, de mayor magnitud. Ha aumentado el derrame pleural izquierdo, con aparición de derrame leve - moderado a derecha. Superficie pericárdica sin alteraciones. Corazón de tamaño normal. Grandes vasos mediastínicos de calibre y trayecto normales. Ateromatosis calcificada aórtica y coronaria. No se observa linfonodos mediastínicos aumentados de tamaño. Esqueleto torácico sin lesiones destructivas ni infiltrativas. Catéter central derecho con extremo distal en vena cava superior. Sonda enteral avanzada a abdomen.

IMPRESIÓN DIAGNÓSTICA:
Signos de edema pulmonar. Leve a moderado derrame pleural bilateral y atelectasias de lóbulos inferiores de mayor magnitud que en estudio previo. Ateromatosis aórtica y coronaria.